TC de tórax
Hallazgos: Tubo endotraqueal, con su extremo distal a 41 mm de la carina. Sonda enteral con su extremo distal en el estómago. Árbol traqueo bronquial principal permeable. Persiste leve engrosamiento septal en el lóbulo medio. Persisten algunos quistes pulmonares, de hasta 10 mm, sin cambios. Moderado derrame pleural a derecha, con densidad de líquido, con atelectasia completa del LID. Se ha instalado tubo de drenaje pleural a izquierda, el cual presenta un curso intracisural hacia superior, con disminución significativa del derrame, que actualmente es laminar y mínimo neumotórax ipsilateral. Atelectasia pasiva de los segmentos basales ipsilaterles. Corazón de tamaño normal. Disminución significativa del derrame pericárdico, asociado a cambios posquirúrgicos y a corchetes metálicos pericárdicos a izquierda. Prótesis endovascular en venas cava superior y yugular interna derecha, con signos de trombosis, sin cambios. El tronco venoso braquiocefálico izquierdo se ve representado por un trayecto cordonal calcificado, sin signos de repermeabilización. La vena ácigos persiste de calibre aumentado, asociado a extensa circulación colateral a nivel del mediastino y pared torácica, sin cambios significativos respecto al estudio previo. No se observan linfonodos mediastínicos aumentados de tamaño. Secuela de fracturas costales del sexto al octavo arcos costales izquierdos.
Impresión: Disminución significativa del derrame pericárdico. Moderado derrame pleural derecho, asociado a atelectasia del LID. Mínimo hidroneumotórax izquierdo. Resto del estudio sin cambios significativos.